TC de tórax
Descripción de hallazgos: Examen técnicamente adecuado, con buena opacificación de la arteria pulmonar y sus ramas. Dilatación y defecto de llenado central en la rama para el segmento anterior del lóbulo superior derecho compatible con trombo. Tronco de la arteria pulmonar de 24 mm de diámetro. Cámaras cardiacas de tamaño conservado, con relación VD/VI < 1. Aorta de calibre normal. Calcificaciones aortocoronarias.Pericardio sin alteraciones. No se observan linfonodos mediastínicos ni axilares aumentados de tamaño. Linfonodo cervical inferior derecho de 13 mm, inespecífico. Árbol traqueo-bronquial principal permeable. Derrame pleural derecho de moderada cuantía, densidad de agua, sin signos de loculación. Determina atelectasia parcial del pulmón izquierdo y leve desplazamiento hacia la izquierda de las estructuras del mediastino. Nódulo de 6 mm sólido en el segmento lateral del lóbulo medio (imagen 144). Varios nódulos pleurales sólidos derechos, el mayor de ellos ubicado en el segmento anterior del lóbulo superior, mide 33 x 24 mm, adyacente a los vasos mamarios internos. Se identifican otros nódulos pleurales pequeños adyacentes al 4to y 5to arco costal anterior derechos y en las cisuras derechas, el mayor de ellos en la cisura menor adyacente al hilio de 23 x 15 mm. Pulmones izquierdo sin imágenes de condensación ni nódulos sospechosos. Lesión osteolítica del margen esclerótico pero con compromiso de la cortical anterior del tercio medio del cuerpo del esternón. Material de artrodesis en columna cervical inferior. Mastectomía total izquierda y engrosamiento de las partes blandas de la pared torácica paraesternal izquierda, pudieran corresponder a cambios postratamiento. En las porciones visibles del abdomen se observa parcialmente una hernia de la línea media que contiene parte del cuerpo y antro gástrico y algunas asas intestinales.
Impresión diagnóstica: Tromboembolismo pulmonar segmentario derecho de aspecto agudo, sin signos de sobrecarga ventricular derecha. Moderado derrame pleural derecho y múltiples nódulos pleurales derechos, que puede ser de origen neoplásico. Lesión osteolítica esternal. Nódulo pulmonar del lóbulo medio de naturaleza indeterminada. Ateromatosis aortocoronaria. Hernia abdominal de la línea media con contenido gástrico e intestinal.